Descripción de hallazgos: Árbol tráqueo-bronquial principal permeable. Grandes vasos mediastínicos de trayecto y calibre normal. Catéter venoso central con su extremo distal en vena cava superior. Pulmones bien insuflados, sin imágenes de condensación ni nódulos. Derrame pleural izquierdo de escasa cuantía. Pigtail pleural inferior izquierdo, que ingresa en pared costal lateral. Atelectasias parcial en ambos lóbulos inferiores. Linfonodos mediastínicos sin cambios. Corazón de tamaño normal. Cambios degenerativos de columna dorsal. Foco de enostosis en cuerpo vertebral de T12. Nódulo en lóbulo tiroideo izquierdo, redondeado, de densidad heterogénea, que mide 35 mm.
Impresión diagnóstica: Derrame pleural izquierdo de leve cuantía en relación con un drenaje pleural basal. Atelectasias en ambos lóbulos inferiores. Nódulo tiroideo izquierdo.